Hallazgos: Examen con limitaciones por artefactos de movimiento respiratorio. Arbol traqueobronquial principal permeable. Divertículo traqueal póstero-lateral derecho a nivel cérvico-torácico, de 2 cm. Varias opacidades centrolobulillares de relleno alveolar en segmento posterior del lóbulo superior derecho, agrupadas. Derrame pleural derecho de leve cuantía. Nódulo de 4 mm en el segmento basal lateral del lóbulo inferior izquierdo. Aumento difuso de la densidad del tejido adiposo celular subcutáneo y del mediastino compatible con edema. Estructuras vasculares mediastínicas de aspecto normal. No se ve adenopatías mediastínicas.
Impresión diagnóstica: Opacidades pulmonares en el lóbulo superior derecho, probablemente de etiología infecciosa correspondiente a foco de bronquiolitis. Leve derrame pleural derecho. Nódulo indeterminado del lóbulo inferior izquierdo. Diverticulo traqueal.